Tomografía computada de tórax

Descripción de hallazgos:
Árbol tráqueo-bronquial principal permeable. Grandes vasos mediastínicos de trayecto y calibre normal. Pulmones moderadamente insuflados, con múltiples opacidades nodulares en "vidrio esmerilado" en ambos campos pulmonares, de predominio en los segmentos superiores. Linfonodos mediastínicos paratraqueales, aortopulmonares y paracardiacos que han aumentado levemente de tamaño en relación a examen previo. Leve derrame pleural a derecha, con engrosamiento de las hojas pleurales, sin cambios significativos respecto a examen previo. Corazón de tamaño normal. No se observa derrame pericárdico.

Impresión diagnóstica:
Enfermedad pulmonar difusa, sin cambios significativos respecto a examen previo. Correlacionar con antecedentes clínicos y evolución. Leve derrame pleural a derecha. Adenopatías mediastínicas que han aumentado levemente de tamaño respecto a examen previo.